Informe de TC de tórax

Hallazgos:
Vía aérea principal permeable. Focos de vidrio esmerilado, la mayoría con morfología en "empedrado" y otros pequeños focos de condensación bilaterales que comprometen todos los segmentos pulmonares, de distribución principalmente periférica, con leve predominio izquierdo. Grandes vasos mediastínicos de calibre normal. Corazón de tamaño normal. No se observa derrame pericárdico, tampoco se observa derrame pleural. No se identifica adenopatías. Sin lesiones óseas de carácter agresivo. Lesión focal hepática hipodensa en el lóbulo derecho de aproximadamente 33 mm, que puede corresponder a quiste.

Impresión:
Hallazgos tomográficos altamente sugerentes de neumonía por Covid 19.